TOMOGRAFÍA COMPUTADA DE TÓRAX

DESCRIPCIÓN DE HALLAZGOS:
Artefacto de movimientos respiratorio en ambos lóbulos inferiores. Árbol tráqueo-bronquial principal permeable. Leve enfisema centroacinar en ambos lóbulos superiores. Opacidades reticulares subpleurales de predominio basal. No se identifican focos de condensación ni nódulos. Grandes vasos mediastínicos de trayecto y calibre normal. No se observa derrame pleural. No se observa linfonodos mediastínicos aumentados de tamaño. Corazón de tamaño normal. Calcificaciones parietales en cayado aórtico y aorta descendente.

IMPRESIÓN DIAGNÓSTICA:
Enfisema leve asociado a discreta fibrosis bibasal.